TC DE TÓRAX
HALLAZGOS: Árbol traqueo-bronquial principal permeable. No se observan focos de condensación. Pequeño nódulo poligonal adosado a pleura de 4 mm basal medial del lóbulo inferior derecho (imagen 227), sin cambios respecto estudio previo. Nódulo en vidrio esmerilado. De 6 mm en lóbulo inferior derecho (imagen 164) sin cambios. Superficies pleurales y pericardio sin alteraciones. Corazón de tamaño normal. Grandes vasos mediastínicos de trayecto y calibre normal. Ateromatosis cálcica de la aorta y arterias coronarias. No se observan linfonodos mediastínicos aumentados de tamaño. Esqueleto torácico sin lesiones infiltrativas. Tiroidectomía parcial.
IMPRESIÓN: Nódulo en vidrio esmerilado, de aspecto indeterminado, del lóbulo inferior derecho. Nódulo pulmonar derecho con características de linfonodo típico, sin cambios.